HALLAZGOS: Traquea y bronquios principales permeables y de calibre conservado. Densidad en vidrio esmerilado en ambos pulmones de distribución preferentemente central, mayor en el lóbulo superior izquierdo, que se asocia a leve engrosamiento de septos interlobulillares. Leve derrame pleural bilateral. La vascularización pulmonar es prominente a nivel segmentario, afinándose hacia distal. No se observan destacadas dilataciones vasculares subpleurales. Grandes vasos de configuración y calibre conservado. Corazón de tamaño normal. Ateromatosis aórtica. Vena cava superior prominente. No se observa linfonodos hiliares o mediastínicos aumentados de tamaño. Leve ascitis distribuida principalmente perihepática. Bazo aumentado de tamaño.
IMPRESIÓN: La opacidad en vidrio esmerilado descritas en ambos pulmones pueden estar en el contexto de una insuficiencia cardiaca. No se observan criterios tomográficos de fibrosis o síndrome hepatopulmonar. Leve derrame pleural bilateral. Ateromatosis aórtica.